TOMOGRAFÍA COMPUTADA DE TÓRAX

HALLAZGOS:
Árbol tráqueo-bronquial principal permeable. No se observan imágenes de condensación. Nódulo calcificado en segmento basal posterior del LII de 3 mm, de aspecto benigno. No se observan nódulos de aspecto sospechoso. Patrón reticular basal del LID, sin cambios respecto al examen anterior. Enfisema centrolobulillar y paraseptal principalmente en lóbulos superiores con bulas biapicales, la de mayor tamaño de 20 mm en ápice derecho, sin cambios. Superficies pleurales y pericardio sin alteraciones. Corazón de tamaño normal. Grandes vasos mediastínicos de calibre y trayecto conservado. Reservorio de quimioterapia en el tejido subcutáneo del hemitórax superior derecho y catéter con extremo distal en vena cava superior. No se observan linfonodos mediastínicos aumentados de tamaño. Lesión hipodensa de 5 mm en vértebra T4, sugerente de hemangioma. No se observan lesiones óseas destructivas en el esqueleto torácico.

IMPRESIÓN:
Examen sin evidencias de diseminación de primario conocido. Enfisema asociado a bronquiolitis respiratoria con fibrosis, entidades vinculadas al hábito tabáquico.